ANTECEDENTES:
Neoplasia de próstata operado hace 2 años.

DESCRIPCIÓN DE HALLAZGOS:
Tráquea y bronquios permeables. Leve engrosamiento bronquial bilateral. Aumento de atenuación en vidrio esmerilado bilateral asociado opacidades lineales y retículo periférico en la regiones medias. Se asocia a algunas dilataciones bronquiales y presenta respeto subpleural en la región media de los campos pulmonares. Respeta relativamente también las bases. En el lóbulo inferior izquierdo se observa un pequeño foco ocupación de condensación, de morfología irregular y otro más pequeño en el lóbulo inferior derecho, cuya naturaleza no puedo definir. No se observa derrame pleural. Aorta torácica y arteria pulmonar de calibre conservado. Corazón de tamaño normal. Linfonodos mediastínicos aumentados de tamaño en la regiones paratraqueal y ventana aortopulmonar. Adenopatías hiliares de menor tamaño. En ganglios subcarinal mide 16 mm de eje menor. No se observan algunas adenopatías cervicales inferiores y izquierdas de hasta 10 mm. Linfonodos axilares de tamaño normal. Estructura ósea destacan focos de es fibrosis en el cuerpo vertebral de T4, T10 y de elementos posteriores de este mismo riñón pequeño foco en T2

IMPRESIÓN:
Adenopatías mediastínicas y cervicales inferiores izquierdas. Focos escleróticos óseos compatibles con metástasis Patrón de enfermedad intersticial bilateral inconsistente con UIP. Foco de relleno alveolar inespecífico en el lóbulo inferior izquierdo ¿Inflamatorio?